Informe de TC de tórax
Descripción de hallazgos: Examen técnicamente adecuado, con buena opacificación de la arteria pulmonar y sus ramas. No se observan defectos de llene en el árbol arterial pulmonar compatibles con trombos. Tronco de la arteria pulmonar de 35 mm de diámetro. Corazón levemente aumentado de tamaño, con relación VD/VI < 1. Grandes vasos mediastínicos de calibre conservado. Ateromatosis calcificada aórtica y de vasos supraaórticos. No se observan linfonodos mediastínicos aumentados de tamaño. No se observa derrame pleural ni pericárdico. Vía aérea principal permeable. Leve disminución del volumen pulmonar derecho con atelectasias subsegmentarias basales ipsilaterales. No se observan imágenes de condensación ni nódulos pulmonares mayores de 5 mm. Incurvación escoliótica en S itálica de la columna dorsal que determina asimetría de ambos campos pulmonares. Cambios degenerativos dorsales multisegmentarios.
Impresión: Examen sin evidencia de tromboembolismo pulmonar. Dilatación del tronco de la arteria pulmonar. Cardiomegalia. Atelectasias subsegmentarias basales derechas. Ateromatosis calcificada aórtica y de vasos supraaórticos. Incurvación escoliótica y cambios degenerativos multisegmentarios de la columna dorsal.